TOMOGRAFÍA COMPUTADA DE TÓRAX

HALLAZGOS:
Examen técnicamente adecuado, con buena opacificación del tronco arteria pulmonar y sus ramas. Defecto de llene completo que determina leve dilatación del calibre de las ramas arteriales para lóbulo medio, con leve extensión hacia la arteria pulmonar derecha, y para las ramas para los segmentos basal posterior y lateral del lóbulo inferior derecho. No se observan defectos de llene pulmonares izquierdos. Focos de condensación periférico de base pleural, en el segmento lateral del lóbulo medio, que contacta ambas cisuras, y otro más pequeño en el segmento basal posterior del lóbulo inferior derecho, compatibles con infartos. Corazón de tamaño normal, con adecuada relación VD/VI < 1. No se observa derrame pericárdico. Tronco de la arteria pulmonar de calibre normal, mide 26 mm. Resto de la hora de vasos mediastínicos de trayecto calibre normales. Vía aérea central permeable. No se observan derrame pleural. Linfonodos hiliares prominentes bilaterales de hasta 7 mm. No se identifican adenopatías mediastínicas ni axilares.

IMPRESIÓN:
Tromboembolismo pulmonar lobar del lóbulo medio y segmentarios del lóbulo inferior derecho de aspecto agudo, sin signos de sobrecarga ventricular derecha y con dos infartos pulmonares según lo descrito.